TC de tórax

Hallazgos:
Árbol traqueo-bronquial principal permeable. Atelectasias subsegmentarias bibasales, algo mayor a izquierda. Nódulo de 4 mm en el segmento basal lateral del LID (imagen 84). No se observa foco de condensación. Pequeña bula de 8 mm apical derecha. Superficies pleurales y pericardio sin alteraciones. Corazón de tamaño normal. Grandes vasos mediastínicos de trayecto y calibre normales. Ateromatosis calcificada aortica y de vasos supraaórticos. No se observan linfonodos mediastínicos mayores de 10 mm. Catéter venoso central derecho con extremo distal en vena cava superior. Esqueleto torácico sin lesiones traumáticas ni infiltrativas evidentes.

Impresión diagnóstica:
Nódulo en el lóbulo inferior derecho, inespecifico. Atelectasias subsegmentarias bibasales. Ateromatosis aortica.